Hallazgos: Árbol traqueobronquial principal permeable. El nódulo del segmento basal posterior del lóbulo inferior derecho, mide actualmente mide 12,5 mm y previamente en medía 9 mm (imagen 205). De la misma manera, el nódulo del segmento basal lateral del lóbulo inferior izquierdo, mide actualmente 8 mm y previamente medía 6 mm (imagen 212.). Los nódulos del lóbulo superior derecho también han aumentado de tamaño. No se identifican nuevos nódulos pulmonares. Pleural y pericardio sin alteraciones. No se observan linfonodos mediastínicos aumentados de tamaño. Grandes vasos mediastínicos permeables. La arteria pulmonar mide hasta 29 mm en el tronco. Ateromatosis aórtica. Corazón de tamaño normal. Reservorio de quimioterapia en región pectoral izquierda, con catéter con extremo a nivel de tronco venoso braquiocefálico. Esqueleto torácico sin lesiones infiltrativas.
Impresión: Aumento de tamaño de los nódulos pulmonares con respecto a estudio previo.